TOMOGRAFÍA COMPUTADA DE TÓRAX
HALLAZGOS: Tráquea y bronquios principales de calibre conservado y permeables. Aorta y tronco de arteria pulmonar de calibre conservado. Corazón de tamaño normal. Parénquima pulmonar de adecuada densidad, sin focos de condensación ni nódulos. No se observa derrame pleural ni neumotórax. No se observan linfonodos mediastínicos aumentados de tamaño.
IMPRESIÓN: Tomografía computada de tórax sin contraste, sin hallazgos de significado patológico.